Tomografía computada de tórax
Hallazgos: Árbol traqueo-bronquial principal permeable. Pulmones poco inspirados, con opacidades lineales posteriores, sugerentes de hipoinsuflación. No se observan imágenes de condensación ni nódulos sospechosos. Superficies pleurales y pericardio sin alteraciones. Corazón de tamaño aumentado. Grandes vasos mediastínicos de trayecto y calibre normales. No se observan linfonodos mediastínicos aumentados de tamaño.
Impresión: Examen sin hallazgos sugerentes de lesión traumática. Corazón aumentado de tamaño..